Informe de TC de tórax

Descripción de hallazgos:
Vía aérea principal permeable, con algunas imágenes de secreciones en el lumen de la tráquea. Foco de condensación peribroncovascular en el segmento anterior del lóbulo superior izquierdo, asociado a algunas densidades nodulares y a engrosamiento septal hacia distal. Fenómenos atelectásicos en los lóbulos inferiores. No se observa derrame pleural ni neumotórax. Grandes vasos mediastínicos de calibre normales, con calcificaciones parietales aórticas y en troncos supraaórticos. Corazón de tamaño conservado, con calcificaciones en arterias coronarias y en plano valvular mitral. Linfonodos cervicales inferiores y mediastínicos levemente aumentados de tamaño. Pequeña hernia hiatal por deslizamiento. Catéter venoso derecho con extremo en vena cava superior. Aumento de volumen e hiperdensidad de las partes blandas de la región supraclavicular derecha.

Impresión:
Foco de condensación del lóbulo superior izquierdo compatible con neumonía, edema del parenquima adyacente. Linfonodos cervicales inferiores y mediastínicos levemente aumentados de tamaño. Ateromatosis cálcica aórtica, de troncos supraaórticos y arterias coronarias. Pequeña hernia hiatal por deslizamiento. Hematoma en partes blandas versus adenopatías confluentes de la región supraclavicular y cervical inferior derecha.